TC de tórax
Hallazgos: Árbol tráqueo-bronquial principal permeable. Imagen nodular adosada a bronquio derecho que desaparece tras maniobra tusiva, corresponde a secreciones. Grandes vasos mediastínicos de trayecto y calibre normal. Pulmones bien insuflados, sin imágenes de condensación. Tenues opacidades centrolobulillares en lóbulos ssuperiores. No se observa derrame pleural ni neumotórax. No se observa linfonodos mediastínicos aumentados de tamaño. Corazón de tamaño normal.
Impresión: Bronquiolitis respiratoria de carácter leve.